TC de tórax

Antecedentes:
Síndrome febril en estudio.

Descripción de hallazgos:
Tráquea y bronquios permeables. Derrame pleural bilateral leve mayor a izquierda con atelectasia pasiva en el parénquima pulmonar adyacente. No se observan focos de condensación ni nódulos mayores de 3 mm. Arteria pulmonar de calibre conservado. Aorta torácica trayecto y calibre normal. Placas de ateroma en la pared aórtica y arterias coronarias. Corazón de tamaño normal. No se observan adenopatías hiliares mediastínicas. Sonda enteral avanzada al abdomen. Estructura ósea sin lesiones destructivas o infiltrativas.

Impresión:
Leve derrame pleural bilateral y atelectasia basal adyacente.